DESCRIPCIÓN DE HALLAZGOS: Via aérea central permeable. El nódulo sólido de 7 mm del lóbulo inferior izquierdo, no presenta cambios significativos (imagen 199). No han aparecido otros nódulos pulmonares. Han aumentado de tamaño unos linfonodos diafragmáticos anteriores y posteriores derechos. Los anteriores han aumentado a 8 mm en el eje menor, el posterior a 12 mm en el eje menor. Corazón de tamaño normal. Grandes vasos mediastínicos de trayecto y calibre normal. Mínima ateromatosis aórtica y coronaria. No se observa linfonodos mediastínicos aumentados de tamaño Esqueleto torácico sin lesiones de aspecto agresivo. Catéter con extremo distal en vena cava superior.
IMPRESIÓN DIAGNÓSTICA: Nodulo pulmonar solido del LII estable en tamaño. Aumento de tamaño de linfonodos diafragmáticos anterior y posterior a derecha.